TC DE TÓRAX

HALLAZGOS:
Árbol traqueo-bronquial principal permeable. No se identifica focos de condensación. Opacidad nodular sólida del segmento apical del lóbulo superior derecho (imagen 32), de límites parcialmente definidos, con broncograma aéreo, que no presenta variaciones, mide 12 mm. Pequeños nódulos menores de 5 mm bilaterales, también estables. No han aparecido nuevos nódulos. Leve enfisema pulmonar paraseptal. No se observa derrame pleural ni neumotórax. Superficies pleurales y pericardio sin alteraciones. Corazón de tamaño normal. Grandes vasos mediastínicos de calibre y trayecto conservado. Placas ateromatosas calcificadas aórticas y de vasos coronarios. No se observa linfonodos mediastínicos aumentados de tamaño. Esqueleto torácico sin evidencias de lesiones traumáticas ni destructivas. Pequeñas hernias diafragmáticas posteriores con contenido adiposo, sin cambios. Hernia hiatal por deslizamiento.

IMPRESIÓN DIAGNÓSTICA:
Opacidad nodular del lóbulo superior derecho, sin variaciones con respecto al estudio previo. Pequeña hernia hiatal. Ateromatosis aortocoronaria. Leve enfisema pulmonar.